TC de tórax
Descripción de hallazgos: Árbol traqueobronquial principal permeable. Parénquima pulmonar sin imágenes de condensación. No se aprecia nódulos sospechosos. Superficies pleurales y pericardio sin alteraciones. Corazón de tamaño normal. Grandes vasos mediastínicos de trayecto y calibre normales. No se observa linfonodos mediastínicos aumentados de tamaño. No se aprecia lesiones óseas traumáticas ni destructivas. Cambios degenerativos de la columna vertebral.
Impresión: Sin evidencias de diseminación secundaria.